TOMOGRAFÍA COMPUTADA DE TÓRAX
HALLAZGOS: Arbol traqueo-bronquial principal permeable. Leve ascenso del hemidiafragma izquierdo. Pulmones sin imágenes de condensación ni nódulos mayores de 3 mm. Fenómenos atelectásicos basales izquierdos. Quiste enfisematoso del lóbulo superior izquierdo sin cambios en comparación a examen previo. Superficies pleurales y pericardio sin alteraciones. Corazón levemente aumentado de tamaño. Calcificación del anillo de la válvula mitral. Vasos del mediastino de calibre y trayecto normales, calcificaciones parietales aórticas. No se observan adenopatías mediastínicas, hay ganglios de menos de 10 mm en la región prevascular que no presentan variaciones respecto a control previo. Cambios postquirúrgicos de esófago-entero anastomosis. Reservorio de quimioterapia en pared torácica superior derecha con extremo distal de catéter insinuado en la aurícula derecha.
IMPRESIÓN: Sin evidencias actual de diseminación torácica. Ateromatosis aórtica.